DESCRIPCIÓN DE HALLAZGOS:
Árbol traqueo-bronquial principal permeable. No se observan focos de condensación ni nódulos mayores de 5 mm. No se observa engrosamiento ni derrame pleural. Tampoco hay neumotórax. Pequeño quiste aéreo en el lóbulo superior izquierdo, inespecífico. Corazón de tamaño normal. No se identifica engrosamiento ni derrame pericárdico. Grandes vasos mediastínicos de trayecto y calibre conservados. No hay adenopatías hiliares ni mediastínicas. Ya no son visibles las adenopatías retrocrurales descritas en el control anterior. No se observa lesiones óseas traumáticas ni destructivas en el esqueleto torácico.

IMPRESIÓN DIAGNÓSTICA:
Desaparición de las adenopatías retrocrurales descritas previamente. Resto del estudio sin hallazgos patológicos.